TC de tórax
Hallazgos: Artefacto por movimiento respiratorio, que disminuye la calidad de imagen. Árbol tráqueo-bronquial principal permeable. Leve engrosamiento bronquial. Pulmones sin imágenes de condensación ni nódulos sospechosos. Atelectasias subsegmentarias basales laterales en el lóbulo inferior izquierdo. Superficies pleurales y pericardio sin alteraciones. No se observa derrame pleural. Grandes vasos mediastínicos de trayecto y calibre normal. Algunas placas ateromatosas mixtas aórticas. Corazón de tamaño normal. No se observa linfonodos mediastínicos aumentados de tamaño. No se aprecia lesiones traumáticas ni destructivas en el esqueleto torácico. Algunos cambios degenerativos en la columna dorsal.
Impresión: Atelectasias basales izquierdas. Ateromatosis aórtica.